Tomografía computada de tórax
Hallazgos: Árbol traqueo-bronquial principal permeable. Pulmones sin imágenes de condensación ni nódulos mayores de 5 mm. Moderado enfisema paraseptal, centrolobulillar y panacinar, de predominio segmentos posteriores de ambos pulmones, con algunas imágenes de atrapamiento aéreo en ambas bases en adquisición en espiración. Atelectasias subsegmentarias bibasales. Superficies pleurales y pericardio sin alteraciones. Corazón de tamaño normal. Grandes vasos mediastínicos de trayecto y calibre normales. Algunas placas de ateroma hipodensas en aorta descendente. No se observa linfonodos mediastínicos aumentados de tamaño. Adenopatías hiliares pulmonares bilaterales de hasta 14 mm. Esqueleto torácico sin lesiones traumáticas ni infiltrativas evidentes.
Impresión: Moderado enfisema pulmonar. Ateromatosis aórtica. Adenopatías hiliares pulmonares bilaterales, inespecíficas.